TC de tórax

Descripción de hallazgos:
Traquea y bronquios principales permeables. Tubo orotraqueal con su extremo a 4 cm de la carina. Condensación en el segmento posterior del LSD. Moderado derrame pleural bilateral, mayor a derecha, asociada a condensación atelectásica bibasal. Nódulos pulmonares sólidos calcificados en lóbulo superior izquierdo y língula, sin cambios. Vasos mediastínicos de trayecto y calibre conservado. No se observan linfonodos mediastínicos mayores a 10mm. Corazón de tamaño normal. Pericardio sin alteraciones Placas ateromatosas calcificadas arco y aorta descendente. Catéter de diálisis yugular derecho con su extremo a nivel de la vena cava inferior. Fracturas costales derechas consolidadas.

Impresión diagnóstica:
Moderado derrame pleural bilateral. Condensación atelectásica bibasal. Condensación en el lóbulo superior derecho, que puede corresponde a un foco infeccioso.